INFORME DE TC DE TÓRAX
HALLAZGOS: Árbol traqueo-bronquial principal permeable. En la región subglótica la tráquea presenta un lumen tortuoso, aunque sin estenosis significativa. Pulmones adecuadamente insuflados. Focos parcheados en vidrio esmerilado centrolobulillares en ambos segmentos superiores de los lóbulos inferiores, algunos de ellos confluentes. No se observan nódulos pulmonares sospechosos. Leve fibrosis paramediastínica en lóbulos superiores, que pudiera corresponder a cambios por radioterapia, a correlacionar con antecedentes. Superficies pleurales y pericardio sin alteraciones. Corazón de tamaño normal. Grandes vasos mediastínicos de trayecto y calibre normales. No se observan linfonodos mediastínicos aumentados de tamaño. Esqueleto torácico sin lesiones traumáticas ni infiltrativas evidentes.
IMPRESIÓN DIAGNÓSTICA: Focos de vidrio esmerilado bibasales, sugerentes de compromiso inflamatorio-infeccioso. Leve fibrosis paramediastínica alta.